INFORME DE TC DE TÓRAX
DESCRIPCIÓN DE HALLAZGOS: Árbol traqueo-bronquial principal permeable. No observo focos de condensación. Nódulos pulmonares sólidos bilaterales, los de mayor tamaño peribronquiales de 13 mm y 7mm en segmento anterior del lóbulo superior derecho (imágenes 119 y 123) y otro de 6 mm en el segmento basal posterior del lóbulo inferior izquierdo (imagen 200). Existen además otros pequeños nódulos no mayores de 3 mm, a modo ejemplo en el lóbulo superior derecho (imágenes 101y 127), en lóbulo medio (imagen 129) en lóbulo inferior derecho (imágenes 184, 189, 201), en lóbulo superior izquierdo (imagen 95) y en el lóbulo inferior izquierdo (imagen 125). Quiste aéreo aislado en segmento superior del LID, de 7 mm. Leve derrame pleural bilateral mayor a derecha. Atelectásicas basales posteriores derechas asociadas a derrame. Corazón de tamaño normal. Pericardio sin alteraciones. Calcificaciones en arterias coronarias y en el plano valvular mitral. Grandes vasos mediastínicos de calibre conservado. Algunos calcificaciones en linfonodos mediastínicos. No se observan adenopatías mediastínicas, hiliares ni axilares. Esqueleto torácico sin lesiones traumáticas ni infiltrativas evidentes.
IMPRESIÓN: Nódulos pulmonares de naturaleza indeterminada. Los de mayor tamaño del lóbulo superior derecho si bien pudiera ser de origen inflamatorio, se sugiere controlar . Derrame pleural bilateral mayor a derecha. Ateromatosis coronaria.